Descripción de hallazgos:
Árbol tráqueo-bronquial principal permeable. Grandes vasos mediastínicos de trayecto y calibre normal. Leve enfisema centrolobulillar bilateral. Nódulos pulmonares sin cambios de morfología ni tamaño al comparar con estudio previo. No han aparecido otros nódulos. No se observa derrame pleural. No se observa linfonodos mediastínicos aumentados de tamaño. Corazón de tamaño normal. Pequeñas imágenes óseas escleróticas sin cambios.

Impresión:
Nódulos pulmonares estables en comparación con examen previo. Leve enfisema pulmonar.